HALLAZGOS:
Examen técnicamente adecuado, con buena opacificación de la arteria pulmonar y sus ramas. Defectos de llene central, compatible con trombosis, bilaterales, que compromete ambas arterias pulmonares principales, extendiéndose hacia sus ramas más distales. Tronco de la arteria pulmonar de 30 mm de diámetro. Cámaras cardiacas de tamaño conservado, con relación VD/VI mayor a 1. No Se observa derrame pericárdico. Grandes vasos mediastínicos sin alteraciones. Tenue ateromatosis cálcica del cayado de la aorta. No se observan linfonodos mediastínicos aumentados de tamaño. No se observa derrame pleural Árbol traqueo-bronquial principal permeable. Atelectasia subsegmentaria en el segmento basal medial del lóbulo inferior izquierdo. Nódulos en centrolobulillares, con morfología en "árbol en brote en el segmento distribuidos en el segmento medial del lóbulo medio y segmento superior de lóbulo inferior derecho y segmentos basales y posteriores en lóbulo inferior izquierdo. opacidades en vidrio esmerilado en segmento basal posterior izquierdo. Esqueleto torácico sin lesiones.

IMPRESIÓN:
Signos tomográficos de tromboembolismo pulmonar de aspecto agudo bilateral que compromete las arterias pulmonares principales, con signos de sobrecarga ventricular derecha. Nódulos pulmonares con morfología en "árbol en brotes" bilaterales y opacidades en vidrio esmerilado, inespecífico. Ateromatosis cálcica del cayado aórtico. Aumento del diámetro de arteria pulmonar.